Tomografía computada de tórax
Hallazgos: Aorta torácica ascendente de calibre conservado. Ateromatosis cálcica de aorta descendente y arco aórtico, con múltiples placas hipodensas, de aspecto inestable, la mayor de ellas con una estenosis aproximada de 30% en la aorta descendente supradiafragmática, y algunas placas cálcicas excéntricas. A nivel de la aorta descendente, a 6 cms aproximados del nacimiento de la arteria subclavia izquierda, se observa una úlcera penetrante, el cuál forma un pseudoaneurisma parcialmente trombosado, de 38 x 36 x 41 mm en los ejes transversal, anteroposterior y céfalo caudal , el cuál desplaza levemente la arteria pulmonar interlobar izquierda, sin evidencias de sangramiento activo. No se observan flaps de disección ni hematomas intramurales Tronco de la arteria pulmonar de 26 mm de diámetro. Corazón de tamaño normal. Linfonodos mediastínicos de tamaño normal. Superficies pleurales y pericardio sin alteraciones. Árbol traqueo-bronquial principal permeable. Pulmones adecuadamente insuflados, sin imágenes de condensación. Nódulo calcificado de 2 mm en el segmento lingular. Leve enfisema paraseptal y centrolobulillar, de predominio de los lóbulos superiores. Hernia diafragmática postero lateral izquierda, con contenido adiposo retroperitoneal. Aorta abdominal y arterias iliacas comunes, iliacas internas e iliacas externas permeables y de calibre conservado, con múltiples placas de ateromatosis mixta aorto ilíaca, sin estenosis significativas. Tronco celiaco y arteria mesentérica superior permeables, sin áreas de estenosis. Arteria mesentérica inferior permeable. Arterias renales permeables, de calibre conservado. Placas cálcicas de ambos ostium, sin áreas de estenosis significativas. Eje porto-espleno-mesentérico y venas hepáticas permeables. Vena cava inferior, venas renales y venas iliacas comunes, iliacas internas e iliacas externas permeables, de calibre y trayecto normales. Hígado de forma y tamaño normales, con leve disminución de su densidad, sin lesiones focales. Vía biliar de calibre normal. Vesícula biliar distendida, de pared fina, con contenido homogéneo. Páncreas, bazo, riñones y glándulas suprarrenales de forma y tamaño normales. En el tercio superior del riñón izquierdo se observa un nódulo excéntrico, de 20 mm, que realza tras la administración del medio de contraste, sin invasión evidente de la grasa perirrenal. Quistes renales simple izquierdos, de hasta 48 mm. No se observa nefrolitiasis ni hidronefrosis. Vejiga distendida, de pared fina, con contenido homogéneo. Próstata aumentada de tamaño, mide 52 mm en el eje transverso. Estómago poco distendido. Intestino delgado y colon de disposición y calibre normales. Divertículos de colon, de predominio en colon descendente y sigmoides, sin signos de complicación. No se observa líquido libre peritoneal ni linfonodos retroperitoneales mayores a 10 mm.
Impresión: Úlcera penetrante de aorta descendente supradiafragmática, son formación de pseudoaneurisma, parcialmente trombosada, según lo descrito. Ateromatosis mixta aorto ilíaca y de arterias renales, con formación de placas hipodensas de aspecto inestables, sin estenosis significativas. Nódulo renal izquierdo, sugerente de carcinoma de células renales. Quistes renales izquierdos, Bosniak I. Divertículos de colon, sin signos de complicación. Aumento del tamaño prostático. Esteatosis hepática difusa. Leve enfisema paraseptal y centrolobulillar. Nódulo pulmonar cálcificado lingular, de carácter benigno. Hernia diafragmática postero lateral izquierda de Bochdalek.